TC de tórax
Descripción de hallazgos: Examen técnicamente adecuado, con buena opacificación de la arteria pulmonar y sus ramas. No se observan defectos de llene en el árbol arterial pulmonar compatibles con trombos. Tronco de la arteria pulmonar de 25mm de diámetro. Cámaras cardiacas de tamaño conservado, con relación VD/VI < 1. Grandes vasos mediastínicos sin alteraciones. Algunas placas ateromatosas aórticas. Algunas adenopatías subcarinales y paratraqueales inferiores de hasta 13 mm. Superficies pleurales y pericardio sin alteraciones. Árbol traqueo-bronquial principal permeable. Algunas atelectasias subsegmentarias bibasales y del lóbulo medio, opacidades en vidrio esmerilado parcialmente confluentes apico posterior y basal posterior izquierdas. Esqueleto torácico sin lesiones traumáticas ni infiltrativas evidentes. Adenopatáis cervicales bajas y axilares bilaterales de hasta 12 mm. Se observa incidentalmente lesión focal esplénica de 30 mm, de naturaleza indeterminada. Múltiples adenopatías en cavidad abdominal visible.
Impresión: Examen sin evidencias de tromboembolismo pulmonar. Algunos focos de condensación parcialmente definidos en ambos lóbulos izquierdos, asociados a atelectasia. Adenopatías subcarinales, paratraqueales inferiores, cervicales bajas y axilares, y abdominales que impresionan estar en el contexto de trastorno linfoproliferativo. Lesión focal esplénica de naturaleza indeterminada.